Tomografía computada de tórax

Hallazgos:
Aorta torácica de calibre y trayecto conservados en todos sus segmentos, no se identifican zonas de estenosis, aneurismas, hematomas ni flap de disección. Aorta ascendente mide 33 mm en su diámetro transverso. Troncos supraaórticos, origen de las arterias coronarias, arteria mesentérica superior, tronco celíaco y arterias renales permeables en sus porciones visibles. Tronco de la arteria pulmonar de 33 mm de diámetro, permeable, así como sus ramas principales. Ateromatosis parcialmente calcificada del aorco aórtico y troncos supraaorticos. Origen común de ACC izquierda y tronco braquiocefálico derecho como variante. Corazón de tamaño normal. Pericardio fino. No se observa derrame pleural. Adenopatía paratraqueal inferior derecha y subaórtica de hasta 12 mm. Árbol traqueo-bronquial principal permeable. Engrosamiento difuso de las paredes bronquiales. Extensas opacidades en vidrio esmerilado difusas bilaterales, la mayoría de morfología nodular y peribroncovascular, y en menor medida periféricas con respeto subpleural, sin predominio cefalocaudal. Atelectasias subsegmentarias bibasales. No se observa focos de condensación ni nódulos de aspecto sospechosos. Leve engrosamiento pleuropulmonar posterior apical bilateral. Aumento difuso de la densidad ósea. Secuelas de fracturas consolidadas costales bilaterales. No se observa lesiones agresivas. Espondilosis dorsal multisegmentarias, con prominentes osteofitos en los márgenes anteriores de los cuerpos dorsales medios.

Impresión diagnóstica:
Hallazgos tomográficos concordantes con hemorragia alveolar difusa. Parece menos probable origen inflamatorio-infeccioso (patrón indeterminado para COVID-19). Adenopatías mediastínicas inespecíficas. Dilatación del tronco de la arteria pulmonar, que puede estar en contexto de hipertensión pulmonar. Degeneración esclerótica valvular mitral. Ateromatosis aortica y supraaórtica. Osteoesclerosis difusa compatible con diagnóstico de mielodisplasia.